Informe de TC de tórax
Hallazgos: Árbol tráqueo-bronquial principal permeable. Pulmones sin imágenes de condensación. No se observa derrame pleural. Grandes vasos mediastínicos de trayecto y calibre normal. Corazón de tamaño normal. Algunas calcificaciones en arterias coronarias. No se observa linfonodos mediastínicos aumentados de tamaño. Linfonodo calcificado hiliar izquierdo. Reservorio de quimioterapia en pared torácica anterior izquierda con catéter con extremo en vena cava superior.
Impresión diagnóstica: Examen sin evidencia de diseminación intratorácica de patología de base. Ateromatosis coronaria.